Hallazgos: Tráquea y bronquios principales permeables. No se observa focos de condensación. Persisten sin cambios los nódulos en vidrio esmerilado de 7 mm de diámetro en lóbulo medio y de 5 mm de diámetro en el segmento superior del lóbulo inferior izquierdo. Tampoco han experimentado cambios los pequeños nódulos de 4 mm en el segmento ápico posterior del lóbulo superior izquierdo de ubicación subpleural y el pequeño nódulo de aspecto benigno de 3 mm, calcificado ubicado en el segmento anterior del lóbulo superior izquierdo. Lesión quística de 11 mm en segmento basal posterior del lóbulo inferior izquierdo, sin cambios. No se observa derrame pleural. Corazón de tamaño normal. No se observa derrame pericárdico. Aorta de calibre normal, con placas de ateroma calcificadas. Calcificación de arterias coronarias. No se observa linfonodos mediastínicos mayores de 10 mm de diámetro.
Impresión diagnóstica: Nódulos pulmonares bilaterales, sin cambios respecto a examen previo. Quiste en lóbulo inferior izquierdo, sin cambios. Ateromatosis cálcica aórtica y coronaria.